Informe de TC de tórax
Descripción de hallazgos: Árbol tráqueo-bronquial principal permeable. Grandes vasos mediastínicos de trayecto y calibre normal. Linfonodos pretraqueales parcialmente calcificados, el mayor de 6mm. Pulmones parcialmente insuflados. Imágenes en vidrio esmerilado y bandas atelectásicas en los segmentos basales posteriores de ambos campos pulmonares, probablemente debidos a fenómenos atelectasicos posicionales. En el parénquima pulmonar se observan los siguientes nódulos: Localizacion Tipo Tamaño (mm) Segmento anterior LSD sólido 3 Segmento anterior LSD sólido 11 Segmento posterior LSD sólido 3 Segmento posterior LSD sólido 9 Segmento lateral LMD solido 8 Segmento medial LMD solido 2 Segmento superior LID solido 2 Segmento lateral LII solido 2 No se observa derrame pleural. Corazón de tamaño normal.
Impresión: Múltiples nódulos pulmonares compatibles con implantes secundarios.